Tomografía computada de tórax

Hallazgos:
Adecuada opacificación de arterias pulmonares. No se identifican defectos intraluminales sugerentes de tromboembolismo pulmonar. Árbol tráqueo-bronquial principal permeable. Pulmones bien insuflados. Se observa una lesión quística con contenido aéreo de 34mm en periferia del segmento posterior del lóbulo superior derecho. Leve cantidad de derrame pleural izquierdo, con atelectasia pasiva. No se observa linfonodos mediastínicos aumentados de tamaño. Tronco de arteria pulmonar con diámetro dentro de límites normales. Desde el aspecto más distal del arco aórtico, comprometiendo desde el nivel del origen de la arteria subclavia izquierda, hacia distal, se evidencia un engrosamiento parietal en semiluna, con aumento de la densidad, además de algunas pequeñas placas de ateroma calcificadas.Existe un foco de penetración del contraste a este engrosamiento parietal a nivel del margen cefálico del arco aórtico, a aproximadamente 2.4cm distal del origen de la arteria subclavia izquierda, este defecto mide aproximadamente 1.7 x 1.5 x 0.8cm., su contorno superior, se localiza a 1mm del plano adventicial. Corazón aumentado de tamaño, a expensas principalmente de cavidades izquierdas.

Impresión:
Hallazgos compatibles con hematoma parietal aórtico agudo. Ateromatosis calcica aórtica. Quiste pulmonar derecho con contenido aéreo. Leve derrame pleural izquierdo. Atelectasias subsegmentarias en pulmón izquierdo.